TC DE TÓRAX

HALLAZGOS:
Árbol traqueobronquial principal permeable. Pequeño traqueocele el aspecto posterolateral derecho. No se observan imágenes de condensación, ni nódulos sospechosos. Superficies pleurales y pericardio sin alteraciones. Grandes vasos mediastínicos de tamaño y calibre normal. Corazón de tamaño normal. No se observan adenopatías mediastínicas ni axilares aumentadas de tamaño. Esqueleto torácico sin lesiones traumáticas ni infiltrativas evidentes.

IMPRESIÓN DIAGNÓSTICA:
Examen sin evidencias de diseminación torácica.